Hallazgos:
Cambios postquirúrgicos de prótesis valvular aórtica metálica y de aorta ascendente tubular, sin signos de complicación. En particular se aprecia buena apertura de los discos y no se identifican filtraciones del medio contraste en relación a los sitios de anastomosis. Diámetro máximo en aorta ascendente 37 mm. Arco aórtico torácica de calibre normal. Disección aórtica residual conocida, con extensión desde el arco aórtico, distal a la subclavia izquierda, hasta la arteria ilíaca izquierda. El diámetro máximo del segmento comprometido alcanza los 35,5 mm de la aorta torácica descendente distal, el cual no ha variado significativamente. El lumen falso se observa permeable en toda su extensión, observando numerosos sitios de reentrada. Troncos supraaórticos sin signos de disección. La arteria innominada y carótida común izquierda nacen del falso lumen, observándose permeables y con adecuado flujo distal. La subclavia izquierda nace desde el lumen verdadero. Origen de troncos coronarios permeables, sin placas obstructivas significativas. No se identifica derrame pleural ni pericárdico. Corazón de tamaño aumentado por dilatación de cámaras izquierdas. El VI mide 59 mm en diástole y la aurícula izquierda presenta un área de 40 cm². Colección paramediastínica anterior extrapericárdica, 18 x 73 x 102 mm en sus diámetros transverso, anteroposterior y longitudinal, respectivamente, con un discreto realce tras el uso de contraste, sin variaciones significativas en su tamaño ni características. Árbol traqueo-bronquial principal permeable. No se identifican focos de condensación ni nódulos sospechosos. Bronquiectasias y mínimos cambios fibróticos en el segmento superior del lóbulo inferior izquierdo, sin cambios. No se observa adenopatías hiliares ni mediastínicas. Alambres de esternotomía continuos. Esqueleto torácico sin lesiones infiltrativas evidentes.

Impresión:
Control de disección aórtica Stanford A operada, con disección residual que muestra estabilidad en su diámetro y extensión en el tórax. Colección líquida mediastínica anterior, que no ha variado significativamente y que pudieran corresponder a cambios fibróticos. Se sugiere controlar. Cardiomegalia con dilatación de cavidades izquierdas.